Hallazgos: Aorta torácica de calibre normal en todos sus segmentos, con diámetro máximo de 29 mm en segmento ascendente. Presenta placas parietales calcificadas en el aspecto anterior de la aorta ascendente proximal y en el arco. Troncos vasculares supraaórticos de origen convencional y calibre conservado, con placas calcificadas en sus orígenes. Pericardio fino, sin derrame ni adherencias a la pared anterior del tórax. Distancia del borde posterior del esternón a la pared del ventrículo derecho de aproximadamente 7 mm. Corazón de tamaño normal. Extensas calcificaciones en vasos coronarios. No se observa derrame pleural. Vía aérea central permeable. Pulmones sin imágenes de condensación ni nódulos sospechosos. Bandas atelectásicas subsegmentarias en ambas bases. Linfonodos mediastínicos de tamaño normal. Esqueleto torácico sin lesiones agresivas. Contenido denso de ambas pelvis renales, lo que puede corresponder a excreción tardía de medio de contraste.
Impresión diagnóstica: Ateromatosis aórtica y de vasos supraaórticos, con calcificaciones en aorta ascendente. Enfermedad ateromatosa de vasos coronarios.